INFORME DE TC DE TÓRAX

HALLAZGOS:
Árbol traqueo-bronquial principal permeable. Impactaciones mucosas para los bronquios para el segmento basal lateral derecho, subsegmentario apical del lóbulo superior derecho y para la língula. No se observan foco de condensación. Trazas de enfisema centroacinar. Pequeños nódulos subsólidos en segmento apical de lóbulo superior derecho de hasta 3 mm (imágenes 67 y 68). Pequeño nódulo sólido de 3 mm en el segmento apicoposterior de lóbulo superior izquierdo (imagen 46). No han aparecido nuevos nódulos. Superficies pleurales sin alteraciones. Corazón de tamaño normal. No se observa derrame pericárdico. Calcificaciones de las arterias coronarias. Grandes vasos mediastínicos de trayecto calibre normales. Ateromatosis cálcica marginal del arco aórtico y aorta descendente. No se observan adenopatías mediastínicas, hiliares ni axilares. Reservorio de quimioterapia subcutánea pectoral izquierdo, con extremo distal en vena cava superior. No se observa lesiones óseas traumáticas ni destructivas en el esqueleto torácico. Espondilosis dorsal.

IMPRESIÓN DIAGNÓSTICA:
Pequeños nódulos estables. Mínimo enfisema centroacinar. Ateromatosis aortocoronaria.